Tomografía computada de tórax

Hallazgos:
Árbol traqueo-bronquial principal permeable. Engrosamiento difuso de las paredes bronquiales, especialmente en los lóbulos inferiores, con fenómenos de impactación mucosa de la vía aérea distal. Pulmones sin imágenes de condensación. Nódulo sólido de 5 mm en el segmento lateral del lóbulo medio (imagen 196). Tenue opacidad en vidrio esmerilado poco definida peribroncovascular en el segmento anterior de lóbulo superior derecho, inespecífica. Superficies pleurales y pericardio sin alteraciones. Corazón de tamaño normal. Grandes vasos mediastínicos de trayecto y calibre normales. No se observa linfonodos mediastínicos mayores a 10 mm. No se identifica adenopatías axilares ni supraclaviculares. Esqueleto torácico sin lesiones traumáticas ni infiltrativas evidentes.

Impresión diagnóstica:
Pequeño nódulo pulmonar en el lóbulo medio, de naturaleza indeterminada.